TC de tórax
Antecedentes clínicos debe sospecha de tromboembolismo pulmonar. Hallazgos. Se explora dirigidamente el territorio de arteria pulmonar. Arterias pulmonares, lobares, segmentarias y subsegmentarias de calibre normal, sin defectos endoluminales sugerentes de tromboembolismo. El tronco de la arteria pulmonar mide 31 mm. Tráquea y bronquios de calibre normal, permeables. Algunas secreciones traqueales. Leve engrosamiento de las paredes bronquiales. Algunos granulomas calcificados no mayor 2 mm bilaterales. Enfisema pulmonar centrolobulillar moderado y leve enfisema paraseptal, de predominio ambos lóbulos superiores. Patrón en árbol en brote asociados pequeño foco de condensación en segmento apicoposterior del lóbulo superior izquierdo. Se observa además nódulos centrolobulillares en segmentos basal medial del lóbulo inferior derecho y en menor medida segmentos superior y basales del lóbulo inferior izquierdo. Mosaico perfusión difuso. Quiste pulmonar aislado lóbulo inferior izquierdo de 16 mm. No se observa derrame pleural. Corazón aumentado de tamaño con dilatación ventricular y auricular izquierdas. Calcificaciones en arterias coronarias. No se observan derrame pericárdico. Hipertrofia lipomatosa del septo interauricular como variante. Aorta de calibre y trayecto normales, con placas de ateroma calcificadas en las paredes. Tronco vasculares supraaórticos de calibre normales. No se identifican adenopatías en mediastino. Linfonodos aumentados de tamaño hiliares y paratraqueales. Glándula tiroides con extensión caudal del lóbulo izquierdo hacia mediastino superior. No se identifican lesiones óseas.
Impresión: Examen sin evidencias de tromboembolismo pulmonar. Bronquiolitis exudativa pulmonar bilateral y pequeño foco condensante en lóbulo superior izquierdo, probablemente inflamatorio - Infeccioso. Moderado enfisema pulmonar. Enfermedad la vía aérea pequeña asociado. Leve dilatación de la arteria pulmonar. Cardiomegalia a expensas de cavidades izquierdas. Ateromatosis aorto coronaria.